Hallazgos: Aorta torácica permeable, de calibre y trayecto conservados en todos sus segmentos. Escasas placas de ateroma parcialmente calcificadas que no determinan disminución de su calibre. No se observa flap de disección, hematomas, seudoaneurismas ni áreas de estenosis significativas. Medidas de la aorta torácica: - Plano valvular aórtico: 20 x 29 mm. - Porción sinusal: 32 x 33 x 33 mm. - Unión sino-tubular: 30 x 31 mm. - Aorta ascendente: 35 x 35 mm. - Arco aórtico: 29 x 31 mm. - Istmo: 28 x 28 mm. - Aorta descendente: 26 x 26 mm. - Aorta a nivel del diafragma: 24 x 25 mm. Troncos supraaórticos permeables. Arteria vertebral izquierda nace del arco aórtico como variante anatómica, con placas de ateroma parcialmente calcificadas en su origen que determinan disminución de su calibre de aproximadamente un 75%. Tronco de la arteria pulmonar de calibre normal, mide 25 mm de diámetro. No se identifican trombos en sus ramas principales. Corazón de tamaño normal, sin derrame pericárdico. Cambios postquirúrgicos de revascularización miocárdica (LIMA-ADA). Calcificaciones parietales coronarias. Linfonodos mediastínicos y axilares de tamaño normal. Superficies pleurales sin alteraciones. Árbol traqueo-bronquial principal permeable. Tenue retículo subpleural en el aspecto anterior de lóbulos inferiores, inespecífico. Opacidad en vidrio esmerilado subpleural en segmento superior del lóbulo inferior derecho. No se observa imágenes de condensación ni nódulos sospechosos. Esqueleto torácico sin lesiones de aspecto agresivo. Alambres de esternotomía alineados y continuos. Porciones visibles del abdomen destaca signos de daño hepático crónico. Ausencia del riñón derecho. Lesiones quísticas renales izquierdas. Nefrolitiasis izquierdas no obstructivas. Divertículo duodenal. Todos hallazgos sin cambios.
Impresión: Sin evidencia de lesión aórtica aguda. Enfermedad aterosclerótica aortocoronaria y de troncos supraaórticos, con estenosis significativa del origen de la arteria vertebral izquierda que nace directamente del arco aórtico. Cambios postquirúrgicos de revascularización miocárdica. Opacidad en vidrio esmerilado periférica en el lóbulo inferior derecho, de aspecto inflamatorio - infeccioso.